TC de tórax
Hallazgos: Árbol tráqueo-bronquial principal permeable. Grandes vasos mediastínicos de trayecto y calibre normal. Ateromatosis calcica de arco áortico. Pulmones bien insuflados, sin imágenes de condensación. Atelectasias bibasales asociadas a algunas bronquiectasias por tracción, de especto secuelar. Nódulo calcificado de 3mm en el segmento anteromedial del lóbulo inferior izquierdo. Nódulo poligonal de 4mm en el segmento lateral del lóbulo medio. Nódulo de 4mm poligonal en la cisura mayor derecha. No se observa derrame pleural. Linfonodo retrocrural de 11 mm de diámetro. Corazón de tamaño normal. Sonda naso gástrica con extremo distal en fondo gástrico.
Impresión: Nódulo pulmonar calcificado de aspecto benigno Nódulos pulmonares de naturaleza indeterminada. Adenopatia retrocrural. Atelectasias bibasales de aspecto secuelar.